Hallazgos:
Traquea y bronquio principales permeables, de calibre conservado. Parénquima pulmonar de estructura normal, sin focos de condensación ni nódulo pulmonares. No se observa derrame pleural. Grandes vasos de trayecto normal. La aorta ascendente mide 35 mm y la descendente mide 27 mm. El tronco de la arteria pulmonar mide 34 mm. Placas de calcio en aorta y arterias coronarias. Vasos pulmonares tortuosos y de mayor diámetro que su bronquio acompañante. El corazón es de tamaño normal. Engrosamiento de la pared del VD. Pericardio sin alteraciones. No se observan linfonodos mediastínicos, hiliares ni parietales.

Impresión diagnóstica:
Signos tomográficos de hipertensión pulmonar. Aterosclerosis aórtica y coronaria.